TC de tórax
Hallazgos: Traquea y bronquios permeables, de calibre normal. No se observan focos de condensación ni nódulos mayores de 5 mm. Persiste un nódulo es 4 mm en el lóbulo inferior izquierdo sin cambios de morfología o tamaño (imagen 141). Granulomas calcificados bilaterales. Superficies pleurales normales, sin derrame. Aorta torácica y arteria pulmonar de calibre conservado. Corazón de tamaño normal. Linfonodos hiliares y mediastínicos de tamaño normal. No se identifican lesiones óseas.
Impresión: Pequeño nódulo pulmonar izquierdo sin cambios.